DESCRIPCIÓN DE HALLAZGOS: Arbol traqueo bronquial principal permeable. En el parénquima pulmonar no visualizo áreas de condensación ni nódulos. Pequeñas opacidades planas en segmento basal posterior del lóbulo inferior izquierdo y língula inferior, de aspecto atelectásico, una opacidad más pequeña de estas mismas características en segmento anterior del lóbulo superior derecho. No hay adenopatías mediastínicas. Aorta y arteria pulmonar de calibre normal. Corazón de tamaño normal. No hay alteraciones pericárdicas. Cambios degenerativos de la columna dorsal.
IMPRESIÓN: Pequeñas opacidades atelectásicas bilaterales.